Hallazgos: En el lóbulo superior derecho se encuentra un área de relleno alveolar relativamente bien delimitada, que compromete el vértice del lóbulo superior derecho, de menor cuantía con respecto a estudio previo Pequeña opacidades en el segmento posterior del lóbulo superior derecho y áreas en vidrio esmerilado en el segmento anterior y posterior de este mismo lóbulo. En el segmento superior del lóbulo inferior derecho se visualiza un área de condensación periférica con pequeña cavitación central de similar tamaño con respecto a estudio previo. Atelectasia pasiva gravitatorio dependiente en lóbulo inferior izquierdo. No se visualiza derrame pleural No se visualiza adenopatías mediastínicas. Arbol tráqueo bronquial, vasos mediastínicos y corazón sin cambios respecto a estudio previo. Aplastamiento del cuerpo vertebral de D6 y D12.
Impresión diagnóstica: Focos de condensación en lóbulo superior derecho, de menor tamaño con respecto a estudio previo. Pequeño foco cavitado de condensación del segmento superior del lóbulo inferior derecho, sin cambio respecto a estudio previo. El aspecto de estas alteraciones es más compatible con un cuadro infeccioso multifocal que con patología metastásica.